INFORME DE TC DE TÓRAX
HALLAZGOS: Adquisición en espiración. Examen con buena opacificación de la arteria pulmonar y sus ramas. No se observan trombos de tipo agudo ni crónico. Tronco de la arteria pulmonar de calibre conservado, mide 29 mm de diámetro, sin embargo, en ramas pulmonares principales están dilatadas, tortuosas y sufren amputación brusca hacia la periferia. Aorta de calibre normal, con calcificaciones parietales. Corazón aumentado de tamaño globalmente, con mayor dilatación de las aurículas, con relación VD /VI menor de 1. Calcificaciones en arterias coronarias. Pericardio sin alteraciones. Calcificación del anillo mitral. Derrame pleural leve a izquierdo y mínimo derecho. No se observan linfonodos mediastínicos mayores de 10 mm de diámetro. Tráquea y bronquios principales permeables. Pulmones sin imágenes de condensación ni nódulos sospechosos. Secuelas de fracturas costales bilaterales. No se observa lesiones óseas infiltrativas. Colapso de cuerpo vertebral T6, con preservación del muro posterior vertebral. También hay disminución de altura de otros cuerpos vertebrales dorsales medios. Tiroides con aumento de tamaño del lóbulo derecho y nódulos hipodensos.
IMPRESIÓN DIAGNÓSTICA: Sin evidencias de tromboembolismo pulmonar. Algunos signos tomográficos de hipertensión pulmonar. Cardiomegalia. Derrame pleural bilateral leve. Ateromatosis aórtico-coronaria. Acuñamiento vertebral dorsal medio.